Tomografía computada de tórax
Hallazgos: Árbol traqueo-bronquial principal permeable. Pulmones adecuadamente insuflados. Extenso foco de condensación en el segmento superior del lóbulo inferior derecho, asociado a pequeños focos de relleno alveolar adyacentes, algunos en vidrio esmerilado. Engrosamientos apicales bilaterales, de aspecto cicatricial. Nódulos pulmonares menores a 3 mm en el segmento anterior y ápico posterior del lóbulo superior izquierdo. No se observa derrame pleural. Corazón de tamaño normal. Pericardio sin alteraciones. Grandes vasos mediastínicos de trayecto y calibre normales. No se observan linfonodos mediastínicos aumentados de tamaño. Esqueleto torácico sin lesiones traumáticas ni infiltrativas evidentes.
Impresión: Foco de condensación del lóbulo inferior derecho, asociado a focos de relleno alveolar adyacentes, que impresionan en contexto de cuadro inflamatorio-infeccioso en evolución. Nódulos pulmonares de naturaleza indeterminada.